TC de tórax

Hallazgos:
Árbol traqueobronquial principal permeable. Parénquima pulmonar insuflado, sin imágenes de condensación, ni nódulos sospechosos. Corazón y grandes vasos del mediastino de calibre y trayecto normal. No se demostró adenopatías mediastínicas. Superficies pleurales, pericardio sin alteraciones. Fenómenos degenerativos de columna dorsal. No hay lesiones óseas destructivas.

Impresión:
Sin evidencia de diseminación torácica.